HALLAZGOS: No es árbol traqueo-bronquial principal permeable. No se identifica imágenes de condensación. El nódulo del segmento anterior del lóbulo superior derecho no presenta cambios, actualmente mide 3 mm (imagen 102). No han aparecido otros nódulos aspecto sospechoso. Superficies pleurales y pericardio sin alteraciones. Corazón de tamaño normal. Grandes vasos mediastínicos de calibre y trayecto conservados. No se identifica linfonodos mediastínicos aumentados de tamaño. Esqueleto torácico sin lesiones óseas traumáticas ni destructivas evidentes. Espondilosis dorsal.
IMPRESIÓN DIAGNÓSTICA: Estudio sin evidencias de metástasis de primario conocido.